TC DE TÓRAX
DESCRIPCIÓN DE HALLAZGOS: Vía aérea principal permeable. Nódulo pulmonar en segmento anterior del LSD, mide 4 mm (imagen 134). Nódulo pulmonar en el segmento superior del LID, mide 3 mm (imagen 136). Nódulo subpleural en la cisura mayor derecha, mide 4 mm (imagen 103). Dos nódulos de 3 mm y uno de 4 mm en el segmento basal lateral del LII (193 y 206) y otro en el segmento anterior del LSI (74). Nódulo calcificado en la língula, mide 3 mm ( imagen 140), benigno. No se observa condensación ni derrame pleural. Superficies pleurales y pericardio sin alteraciones. Grandes vasos mediastínicos de calibre y trayecto normal. Corazón de tamaño normal. No se observa linfonodos mediastínicos aumentados de tamaño. Linfonodos cervicales inferiores izquierdos de hasta 13 mm, inespecíficos. Esqueleto torácico sin lesiones traumáticas ni destructivas. Pequeña hernia hiatal por deslizamiento. Disminución difusa de la densidad hepática. Pequeños divertículos en colon transverso, sin signos de complicación.
IMPRESIÓN: Pequeños nódulos pulmonares bilaterales de naturaleza indeterminada. Pequeña hernia hiatal. Esteatosis hepática difusa.